Informe de TC de tórax

Hallazgos:
Tráquea y bronquios principales permeables. No se observan focos de condensación en el parénquima pulmonar. Moderado enfisema centrolobulillar y paraseptal de predominio en ambos lóbulos superiores. No se identifican nódulos pulmonares sospechosos. Pleura y pericardio sin alteraciones. Cicatriz apical derecha, sin cambios. Corazón de tamaño normal. Grandes vasos mediastínicos de calibre y trayecto normales. Adenopatías paratraqueales derechas descritas en exámenes previos miden 6 mm, 5 mm y 8 mm (imágenes 80, 114 y 126), sin cambios significativos. No se observan linfonodos mediastínicos e hiliares mayores a 10 mm. Sin lesiones óseas destructivas.

Impresión:
Moderado enfisema pulmonar. Linfonódulos paratraqueales sin cambios significativos.